Hallazgos: Adecuada opacificación de grandes vasos torácicos. Aorta torácica permeable, de trayecto y calibre habitual. No se observan signos de diseccion, ulceras penetrantes ni hematomas parietales. Adecuada opacificación de arteria pulmonar, la que se observa de calibre normal a nivel de su tronco principal (23 mm). No se observan defectos de llene que sugieran trombos. Traquea y bronquios principales permeables. Parénquima pulmonar sin alteraciones, no se observan signos de condensación pulmonar No se observan signos de neumotórax ni derrame pleural. Cavidades cardiacas de tamaño normal, con relación ventrículo derecho/izquierdo menor a uno, normal. No se observa derrame pericárdico No se observan adenopatías hiliares ni mediastinicas. El tronco celiaco, la arteria mesentérica superior, las dos arterias renales derechas y la arteria renal izquierda única, también se encuentran permeables, sin áreas de estenosis ni signos de diseccion.
Impresión diagnóstica: Examen negativo para síndrome aortico agudo. Examen sin hallazgos patológicos